DESCRIPCIÓN DE HALLAZGOS: Árbol traqueo bronquial principal de calibre normal, con algunas secreciones a nivel de la tráquea y bronquio fuente derecho, permeable y con presencia de tubo endotraqueal, con extremo situado a 3.8 cm de la carina. Condensación con componente atelectásica en ambos lóbulos inferiores. No se observa nódulos ni masas pulmonares. Moderado derrame pleural bilateral. Aorta torácica y troncos supraaórticos de calibre normal, permeables, con placas parietales calcificadas, Arteria pulmonar de calibre normal, permeable. Vía venosa central subclavia derecha con extremo en la aurícula derecha. Imagen sospechosa de pequeño trombo en vena yugular derecha. Esófago con sonda nasoenteral avanzada hacia el abdomen. No se observa linfonodos mediastínicos mayores de 10 mm. Corazón de tamaño normal, sin derrame pericárdico.
IMPRESIÓN: Moderado derrame pleural con condensación y atelectasia de ambos lóbulos inferiores. Imagen sospechosa de trombo no oclusivo en vena yugular derecha.